HALLAZGOS:
Se obtiene contraste adecuado de la arteria pulmonar y sus ramas. No se identifica defectos de llene sugerentes de trombo. Corazón de tamaño normal.Relacion VD/VI menor de 1. No se observa dilatación de las arterias bronquiales. Árbol tráqueo-bronquial principal permeable. Grandes vasos mediastínicos de trayecto y calibre normal. Pulmones bien insuflados, sin sombras de condensación ni nódulos. Densidades irregulares perifericas en ambos lobulos inferiores de aspecto inespecifico. No se observa derrame pleural. No se observa linfonodos mediastínicos aumentados de tamaño.

IMPRESIÓN DIAGNÓSTICA:
Examen sin hallazgos patológicos.